TC de tórax

Hallazgos:
Raíz aórtica de calibre conservado, con algunas calcificaciones en porción sinusal. Aorta torácica de calibre normal en todos sus segmentos, con un diámetro máximo de 32 mm en aorta torácica ascendente tubular. Presenta moderada ateromatosis mixta, con algunas calcificaciones más abundantes en el cayado y aorta torácica descendente. No se observan flap de disección, hematomas intramurales ni estenosis significativas. Troncos vasculares supraaórticos de configuración habitual, con placas ateromatosas mixtas, permeables y sin estenosis significativas. Engrosamiento parietal del tronco braquiocefálico derecho y de la carótida común derecha, que impresiona concéntrico y continuo. Engrosamiento parietal algo asimétrico de la carótida común izquierda. Tronco de la arteria pulmonar de calibre normal, mide 27 mm. Corazón de tamaño normal. Calcificaciones en vasos coronarios. Pericardio fino, sin derrame. Vía aérea central permeable. Engrosamiento bronquial difuso. No se identifican imágenes de condensación ni nódulos pulmonares mayores de 5 mm. Bronquiectasias quísticas, la mayoría algo agrupadas en lóbulo superior derecho, língula y en lóbulo inferior izquierdo. Escasas bronquiectasia cilíndricas. Leve enfisema pulmonar centroacinar y paraseptal mayor en lóbulos superiores y escasas opacidades reticulares subpleurales bilaterales asociadas a tenue vidrio esmerilado más acentuado en bases pulmonares. No se identifican adenopatías mediastínicas. Adenopatías axilares y retropectorales derechas, que miden hasta 24 mm en su eje axial mayor. Esqueleto torácico sin lesiones agresivas evidentes. Nódulos tiroideos bilaterales, uno de mayor tamaño a izquierda de 9mm con pequeña calcificación. Pequeña hernia hiatal. Linfonodos periesofágicos menores de 5 mm.

Impresión diagnóstica:
Moderada ateromatosis mixta aórtica y de troncos vasculares supraaórticos. El engrosamiento parietal concéntrico del tronco braquiocefálico derecho y de la carótida común derecha sugieran considerar la posibilidad de un compromiso inflamatorio sobreagregado o intercurrente. Adenopatías axilares y retropectorales derechas. Ateromatosis de vasos coronarios. Enfisema pulmonar y opacidades reticulares incipientes, posiblemente en contexto del habito tabáquico. Bronquiectasias quísticas. Nódulos tiroideos. Hernia hiatal.